TOMOGRAFÍA COMPUTADA DE TÓRAX
DESCRIPCIÓN DE HALLAZGOS: Árbol tráqueo bronquial principal permeable. No se observa condensación. Dos pequeños nódulos de 2 y 3 mm en el LSD. Opacidad nodular en el LID de aspecto benigno. Fina banda atelectásica lingular. Superficies pleurales y pericárdicas sin alteraciones. Silueta cardiaca de tamaño normal. Grandes vasos mediastínicos de tamaño y trayecto normal. Tronco de la arteria pulmonar mide 22 mm, arteria aorta ascendente 26 y arteria aorta descendente 23 mm. Presenta algunas placas calcificadas en cayado de la aorta. Linfonodos mediastínicos de tamaño normal. Esqueleto óseo sin lesiones.
IMPRESIÓN: Pequeños nódulos pulmonares derechos de naturaleza indeterminada. Ateromatosis cálcica aórtica.